Tomografía computada de tórax

Descripción de hallazgos:
Sutura metálica parenquimatosa apical derecha con bandas fibrorretráctiles pleuropulmonares asociadas. Colección hidroaérea de 20 mm de diámetro mayor que impresiona de ubicación extrapleural, apical derecho. No se observa focos de condensación. Dos nódulos subsólidos de 4 mm en el lóbulo medio, imagen 164 e imagen 112. Tronco de la arteria pulmonar de 24 mm. Cámaras cardíacas de tamaño conservado, con relación VD/VI < 1. Grandes vasos mediastínicos de trayecto y calibre normales. Leve neumomediastino. Pericardio sin alteraciones. Leve derrame pleural derecho con engrosamiento y captación de la pleura parietal, sugerente de organización. No se observan linfonodos mediastínicos mayores a 10 mm. Esqueleto torácico sin lesiones de aspecto agresivo.

Impresión:
Leve derrame pleural derecho con signos de organización. Cambios postquirúrgicos apicales derechos, con colección hidroaérea extrapleural. Nódulos subsólidos en el lóbulo medio. Controlar.